TC de tórax

Hallazgos:
Vía aérea central permeable. Pulmones de volumen normal. Cicatrices retráctiles en los segmentos apical y posterior del lóbulo superior derecho. No se demostró masas o nódulos pulmonares. Ha disminuido el derrame pleural bilateral, actualmente correspondiente a una lámina de 1-2 cm, sin evidencias de encapsulamiento. Aorta torácica y arteria pulmonar de calibre normal. Corazón de tamaño normal. No hay derrame pericárdico. Calcificaciones coronarias. No se demostró adenopatías mediastínicas hiliares ni supraclaviculares. No se demostró lesiones óseas. Ateromatosis cálcica coronaria.

Impresión diagnóstica:
Sin evidencias de diseminación torácica de primario conocido. Mínimo derrame pleural bilateral, de menor cuantía que en estudio previo.